Hallazgos:
Se obtiene contraste adecuado de la arteria pulmonar. No se observa defectos de llene sugerentes de tromboe de trombo. El tronco de la arteria pulmonar se observa de calibre normal. Discreto aumento de tamaño de las cámaras cardiacas a derecha. Patrón de aumento de la densidad pulmonar caracterizado por densidades reticulares asociadas a bronquiolectasias por tracción, sin panal. Se observa áreas de atenuación en vidrio esmerilado asociadas al patrón reticular. Linfonodos mediastínicos aumentados de tamaño.

Impresión:
Examen negativo para tromboembolismo pulmonar. Enfermedad pulmonar difusa con elementos de fibrosis. El componente en vidrio esmerilado difuso hace plantear la posibilidad de una fase acelerada de su enfermedad pulmonar de base o bien un cuadro de infección sobreagregado.